Informe de TC de tórax
Hallazgos: Aorta torácica de calibre normal, signos de cirugía de revascularización miocárdica, con puente mamario interno izquierdo y otro puente aorto-coronario ambos permeables. Tronco supraaórtico de ramificación convencional, arteria mamaria interna derecha permeable. Tronco de la arteria pulmonar de calibre normal, al igual que sus ramas intrapulmonares. Corazón aumentado de tamaño, con válvula protésica en posición mitral. Derrame pleural bilateral de leve cuantía. Vía venosa yugular izquierda con extremo distal insinuado en aurícula derecha. Cambios post quirúrgicos de esternotomía con sutura de alambre, que muestra signos de no-unión y áreas de osteolisis en el cuerpo de esternón, asociado a un defecto de las partes blandas. Traquea y bronquios principales permeables. Pulmones poco insuflados con atelectasia pasiva de los lóbulos inferiores y signos de edema intersticial.
Impresión: Esternotomía con signos de no unión y áreas de osteolisis asociado a un defecto de las partes blandas. Leve derrame pleural bilateral. Signos de edema pulmonar intersticial.